Informe de TC de tórax

Hallazgos:
Árbol traqueo-bronquial principal permeable. Pulmones adecuadamente insuflados, sin imágenes de condensación ni nódulos sospechosos. Superficies pleurales y pericardio sin alteraciones. Corazón de tamaño normal. Grandes vasos mediastínicos de trayecto y calibre normales. El tronco de la arteria pulmonar mide 26 mm. No se observan linfonodos mediastínicos aumentados de tamaño. Hemangiomas en cuerpos vertebrales desde D5 a D7. Leve espondilosis dorsal, sin lesiones destructivas evidentes. Nódulo tiroideo derecho de 8 mm.

Impresión:
Examen sin evidencias de diseminación intratorácica de su patología de base.